INFORME DE TC DE TÓRAX
HALLAZGOS: Árbol traqueo bronquial principal permeable, con secreciones en su lumen. Hemotórax derecho, de similar tamaño. Neumotórax residual laminar, con tubo de drenaje pleural percutáneo ubicado en la cisura menor. Atelectasia parcial pasiva de segmentos basales derechos de similar cuantía que en examen previo. Vidrio esmerilado en segmentos basal lateral y basal posterior izquierdo. Patrón intersticial bilateral sin cambios respecto a estudio previo. Corazón aumentado de tamaño, a expensas de crecimiento auricular. Pericardio sin alteraciones. Grandes vasos mediastínicos de calibre y trayecto normales, permeables. Catéter venoso central ingresando por vena subclavia izquierda y con extremo distal insinuado en la aurícula derecha. Sonda enteral con extremo distal avanzado hacia el estómago. Adenopatía yugular inferior izquierda de mayor tamaño que estudio previo, actualmente mide 36 mm de diámetro, con áreas hipodensas, que comprime la vena yugular interna izquierda. Noveno arco costal derecho con deformidad y probable secuela de fractura antigua consolidada. Cambios degenerativos en la columna dorsal.
IMPRESIÓN: Hemotórax derecho sin cambios. Neumotórax laminar residual derecho. Adenopatía de la cadena yugular interna izquierda, de mayor tamaño que en estudio previo. Resto del estudio sin cambios significativos.